Hallazgos: Árbol traqueobronquial permeable. No se observan focos de condensación ni nódulos sospechosos. Pequeño nódulo calcificado en LM benigno. Superficies pleurales y pericardio sin alteraciones. Corazón de tamaño normal. Grandes vasos mediastínicos de trayecto y calibre normal. No se observan linfonodos mediastínicos, hiliares ni axilares aumentados de tamaño. Esqueleto torácico sin lesiones de aspecto agresivo.
Impresión: Sin hallazgos de significado patológico.